Tomografía computada de tórax
Hallazgos: Respecto al estudio previo disponible persiste un nódulo de 6 mm. en el lóbulo inferior derecho, sin variación. No hay nuevos nódulos pulmonares. Las imágenes de linfangitis carcinomatosa presente en ambos lóbulos inferiores y língula no han variado en forma significativa. Persisten adenopatías hiliares bilaterales, de igual tamaño que en estudio previo. Persiste nódulos de partes blandas pre-esternales y adenopatía axilar izquierda, sin variaciones. No observo derrame pleural. La imagen de compromiso mediastínico difuso caracterizado por aumento de la densidad del tejido adiposo persiste sin variación. No hay derrame pericárdico.
Impresión: Control de Ca de mama en tratamiento, no observo variaciones significativas respecto a control previo disponible.